Tomografía computada de tórax

Hallazgos:
Árbol tráqueo-bronquial principal permeable. Pulmones sin imágenes de condensación ni nódulos. Grandes vasos mediastínicos de trayecto y calibre normal. Corazón de tamaño normal. No se observa derrame pleural ni neumotórax. No se observa linfonodos mediastínicos aumentados de tamaño. Fractura no desplazada en el arco anterior de la quinta costilla izquierda, asociado a leve aumento de volumen adyacente.

Impresión:
Fractura no desplazadas en el arco anterior de la quinta costilla izquierda.